TC de tórax

Hallazgos:
Tráquea y bronquios principales permeables. Nódulo sólido de 3 mm en el lóbulo superior derecho, sin cambios respecto a estudio previo. No se observa imágenes de condensación pulmonar. Grandes vasos mediastínicos de calibre y trayecto conservado. El tronco de la arteria pulmonar mide 23 mm, la aorta ascendente mide 33 mm y la aorta descendente mide 23 mm de diámetro mayor, respectivamente. No se observan linfonodos hiliares ni mediastínicos aumentados de tamaño. Corazón de tamaño normal. Pericardio sin alteraciones. Placa calcificada en la pared del arco aórtico. Esqueleto óseo torácico sin alteraciones.

Impresión:
Pequeño nódulo pulmonar de naturaleza indeterminada, sin cambios respecto de estudio previo. Ateromatosis cálcica aórtica.